Informe de TC de tórax
Descripción de hallazgos: Examen técnicamente adecuado, con buena opacificación de la arteria pulmonar y sus ramas. Defectos de llenado y dilatación de las ramas de la arteria pulmonar para los tres del LSD, segmento medial del lóbulo medio y rama lobar inferior derecha, con extensión a todas las ramas segmentarias, compatibles con trombos. El tronco de la arteria pulmonar mide 23 mm. Cámaras cardiacas de tamaño conservado, con adecuada relación ventricular. No se observa derrame pericárdico Ateromatosis cálcica del arco aórtico, vasos supraaórticos y aorta descendente. No se observan adenopatías mediastínicas. Superficies pleurales y pericardio sin lesiones. Árbol traqueobronquial principal permeable. Áreas en vidrio esmerilado periféricas en los segmentos superior y basal posterior del LID. Pequeños focos de relleno alveolar subpleurales basales bilaterales y posteriores en el mismo lóbulo. Bandas atelectásicas en lóbulos inferiores. No se identifican nódulos sospechosos. No se observan lesiones óseas de aspecto agresivo. Calcificaciones mamarias a izquierda.
Impresión: Tromboembolismo pulmonar lobar y segmentario derecho de aspecto agudo, sin signos de sobrecarga ventricular derecha. Pequeños focos de condensación y vidrio esmerilado en el LID, que podrían corresponder a áreas de infarto - hemorragia pulmonar. Ateromatosis aórtica y de vasos supraaórticos.